Hallazgos:
Árbol traqueobronquial principal permeable. Se observan imágenes secuelares en lóbulo superior e inferior derecho, en relación a zonas correspondientes a focos de condensación en examen anterior, e el lobulo superior derecho se asocia imagen lineal hiperdensa compatible con línea de sutura. Los nódulos cavitados descritos en examen anterior han disminuido de tamaño. Nódulo en segmento ápico-posterior en segmento lateral izquierdo sin cambios con respecto al examen anterior. No se observan nuevas lesiones. No se observa derrame pleural ni neumotórax. No se observan adenopatías mediastínicas. Aumento difuso del tejido adiposo mediastínico compatible con lipomatosis. Corazón de tamaño normal.

Impresión diagnóstica:
Control satisfactorio de aspergilosis pulmonar tratada.